HALLAZGOS:
Árbol tráqueo-bronquial principal permeable. Grandes vasos mediastínicos de trayecto y calibre normal. Pulmones moderadamente insuflados. Opacidades lineales basales bilaterales. Atelectasia parcial cicatricial en segmento lingular inferior. No observo imágenes de condensación ni nódulos mayores de 3 mm. No se observa derrame pleural. No se observa linfonodos mediastínicos aumentados de tamaño. Corazón de tamaño normal. Leve cantidad de líquido pericárdico. En cortes superiores de abdomen se observan múltiples lesiones focales hepáticas hipodensas, bien definidas, de hasta 13mm. Hay una lesión focal hepática de 16 mm en el lóbulo derecho que no era evidente en estudio anterior del año 2008.

IMPRESIÓN:
Opacidades lineales basales bilaterales que corresponden a bandas cicatriciales o atelectasias subsegmentarias. Lesiones focales hepáticas que se sugiere estudiar de forma dirigida.